Tomografía computada de tórax

Hallazgos:
Árbol tráqueo-bronquial principal permeable. Pulmones bien insuflados. No se observa nódulos pulmonares sospechosos, mayores de 3 mm de diámetro. No se observa derrame pleural. No se observa linfonodos mediastínicos aumentados de tamaño. Corazón de tamaño normal. Grandes vasos mediastínicos de trayecto y calibre normal. Calcificaciones parietales a nivel del cayado aórtico y arterias coronarias. Espondilosis dorsal baja. Hemangioma del cuerpo vertebral D10.

Impresión diagnóstica:
Ateromatosis aórtica y de arterias coronarias.